Informe de TC de tórax
Hallazgos: Árbol traqueobronquial principal permeable. No se identifican focos de condensación. Escasas opacidades nodulares menores de 3 mm periféricas y algo mayores en lóbulos superiores, inespecíficos. Nódulos calcificados en lóbulos superior e inferior derechos de 5 mm, benignos. Finas atelectasias bibasales. Corazón de tamaño normal. Pericardio fino, sin derrame. Calcificaciones coronarias. Derrame laminar izquierdo. A derecha no se aprecia derrame. Grandes vasos mediastínicos de calibre y trayecto conservados. Placas ateromatosas mixtas en el arco aórtico. Linfonodos mediastínicos de tamaño normal. Esqueleto torácico sin lesiones agresivas evidentes. Secuelas de fractura consolidada del sexto arco costal izquierdo. Cambios degenerativos en columna dorsal. Glándula tiroides aumentada difusamente de tamaño, de aspecto heterogéneo y con nódulos hipodensas en su espesor. Cambios de aspecto edematoso de partes blandas de la pared toracoabdominal.
Impresión: Derrame pleural laminar izquierdo. Ateromatosis aortocoronaria. Bocio multinodular. Cambios de aspecto edematoso de la pared toracoabdominal.